TC de tórax
Hallazgos: Arbol traqueobronquial principal permeable. Grandes vasos mediastínicos de calibre y trayecto normal. Ateromatosis cálcica aórtica y de arterias coronarias. Pulmones adecuadamente insuflados sin imágenes de condensación. Se observan pequeños nódulos pulmonares bilaterales menores de 4 mm, sin cambios al comparar con estudio previo. No se observan linfonodos mediastínicos aumentados de tamaño. No se observa derrame pleural ni neumotórax. Corazón de tamaño normal. No se observa derrame pericárdico. Espondilosis dorsal. Hernia hiatal por deslizamiento.
Impresión diagnóstica: Nódulos pulmonares de carácterísticas indeterminadas, sin cambios respecto a examen previo. Ateromatosis cálcica aórtica coronaria.